Informe de TC de tórax
Descripción de hallazgos: Árbol traqueobronquial principal permeable. Escasas secreciones mucosas en el bronquio intermedio. No se observan focos de condensación. Nódulo pulmonar de 6 mm en la cisura mayor derecha, poligonal, con aspecto de linfonodo. No se observan nódulos pulmonares de aspecto sospechoso. Sin derrame pleural ni engrosamientos pleurales. Grandes vasos mediastínicos de trayecto y calibre habitual. Pequeñas placas de ateroma cálcico y no cálcica aórticas. Corazón de tamaño normal, sin derrame pericárdico. No se observan linfonodos mediastínicos aumentados de tamaño. Sin lesiones óseas de aspecto agresivo.
Impresión diagnóstica: Ateromatosis aórtica.